Tomografía computada de tórax
Hallazgos: Árbol traqueo-bronquial principal permeable. Atelectasia de aspecto cicatricial en segmento apical del LSD y LM, sin cambios respecto a examen previo. Atelectasias subsegmentarias basales derechas. No se observan imágenes de condensación ni nódulos sospechosos. Engrosamiento pleural basal derecho sin cambios respecto a estudio previo. Corazón de tamaño normal. Pericardio sin alteraciones. Grandes vasos mediastínicos de trayecto y calibre normales. Ateromatosis cálcica aorto-coronaria. No se observan linfonodos mediastínicos aumentados de tamaño. Dilatación esofágica y hernias diafragmáticas posteriores sin cambios. No se observan lesiones óseas destructivas en esqueleto torácico. Aumento de la densidad de partes blandas de mama y axila derechas, consistente con cambios post tratamiento.
Impresión: Examen sin evidencias de diseminación intratoracica de su patología de base, sin cambios significativos respecto al control.